TC de tórax
Hallazgos: Examen técnicamente adecuado, con buena opacificación de la arteria pulmonar y sus ramas. No se observan defectos de llene en el árbol arterial pulmonar compatibles con trombos. Tronco de la arteria pulmonar de 42 mm de diámetro, con dilatación de ramas distales. Cámaras cardiacas aumentadas globalmente de tamaño, con relación VD/VI < 1. Calcificaciones parietales en arco de la aorta y sus porciones ascendente y descendente y de arterias coronarias. La aorta mide 42 mm en su porción ascendente proximal. Linfonodos mediastínicos aumentados de tamaño, el mayor de hasta 11 mm en el espacio prevascular y de hasta 12 mm paraórticos. Árbol traqueo-bronquial principal permeable. Foco de condensación basal derecho, algo mas acentuado respecto a examen previo, y en lóbulo medio, de predominio segmento medial. Opacidad en vidrio esmerilado difuso hacia el ápice pulmonar derecho y en segmentos basales, probablemente en contexto de hipoinsuflación. Moderado derrame pleural derecho, con signos de una pequeña loculación hacia el segmento basal anterior. No se observan nódulos mayores de 3 mm. enfisema centrolobulillar leve. Reservorio de quimioterapia en región torácica superior derecha con catéter con extremo distal en vena cava superior. Prótesis valvular mitral, clips quirúrgicos y elementos de sutura en mediastino. Alambres de esternotomía continuos, con cambios post quirúrgicos con burbujas aéreas.
Impresión: Examen sin evidencias de tromboembolismo pulmonar. Dilatación de la arteria pulmonar, sugerente de hipertensión pulmonar. Foco de condensación basal derecho y en lóbulo medio. Puede ser inflamatorio-infeccioso o atelectásico. Derrame pleural moderado a derecha con signos de loculación. Adenopatías mediastínicas, inespecíficas. Dilatación de aorta ascendente y ateromatosis cálcica aorto-coronaria. Cardiomegalia. Controlar.